Tomografía computada de tórax
Hallazgos: Árbol tráqueo-bronquial principal permeable. Grandes vasos mediastínicos de trayecto y calibre normal. Enfisema centrolobulillar moderado. Disminución del tamaño de la condensación en segmento apicoposterior del LSI y de su cavitación, la que actualmente mide 33 x 25 mm, con franca disminución de las áreas en vidrio esmerilado adyacente. También disminución de la pequeña condensación en el segmento superior del LII, donde se observan además imágenes nodulares con morfología de árbol en brote. Nódulos pulmonares derechos de 5 mm en lóbulo medio y superior. Disminución del tamaño de los linfonodos mediastínicos Corazón de tamaño normal.
Impresión diagnóstica: Disminución significativa del tamaño de la condensación cavitada del LSI así como disminución de los signos de compromiso inflamatorio de la vía aérea distal. Enfisema pulmonar.